Tomografía computada de tórax

Hallazgos:
Tráquea y bronquios principales permeables. Leve enfisema de distribución paraseptal y en ambos lóbulos superiores. Dos nódulos pulmonares no calcificados, de aproximadamente 2 mm cada uno, en segmentos anterior y posterior de lóbulo superior derecho. Nódulo densamente calcificado, de 5 mm en segmento anterior del lóbulo superior izquierdo. Ganglios densamente calcificados en ubicación prevascular y paratraqueal inferior bilateral. No observo adenopatías no calcificadas mediastínicas. Aorta y arteria pulmonar de calibre normal. Corazón de tamaño normal. No observo alteraciones pericárdicas. No hay derrame pleural.

Impresión:
Pequeños nódulos pulmonares de aspecto tomográfico indeterminado. Leve enfisema pulmonar. Granuloma calcificado en lóbulo superior izquierdo y mediastínicos.